Tomografía computada de tórax

Descripción de hallazgos:
Árbol traqueo bronquial principal permeable. No se identifican focos de condensación ni nódulos sospechosos. Bandas atelectásicas en el lóbulo medio, lingula y en ambos lóbulos inferiores. Superficies pleurales y pericardio sin alteraciones. Corazón de tamaño normal. Grandes vasos mediastínicos de calibre y trayecto conservados. No se identifican linfonodos mayores de 10 mm. Esqueleto torácico sin lesiones infiltrativas. Clips quirúrgicos sobreproyectados a la región mamaria derecha.

Impresión:
Bandas atelectásicas en el lóbulo medio, lingula y lóbulos inferiores.